Tomografía computada de tórax
Hallazgos: Examen técnicamente adecuado, con buena opacificación de la arteria pulmonar y sus ramas. No se observan defectos de llene en el árbol arterial pulmonar compatibles con trombos. Tronco de la arteria pulmonar de 21 mm de diámetro. Relación VD/VI < 1. Ambos valores en rango normal. Grandes vasos mediastínicos sin alteraciones. Placas de ateroma aórticas calcificadas. No se observan linfonodos mediastínicos aumentados de tamaño. Corazón de tamaño normal. Superficies pleurales y pericardio sin alteraciones. Árbol traqueo-bronquial principal permeable. Pulmones adecuadamente insuflados, sin imágenes de condensación ni nódulos. Esqueleto torácico sin lesiones.
Impresión: Examen sin evidencias de tromboembolismo pulmonar.